Tomografía computada de tórax

Hallazgos:
Árbol traqueo bronquial principal permeable. Neumotórax derecho de aproximadamente un 20%. Tubo de pleurostomía con extremo distal ubicado en el aspecto medial del lóbulo inferior derecho. Moderado enfisema de las partes blandas de la pared toracoabdominal, región cervical y brazo a derecha. No se observa neumotórax a izquierda. Bandas atelectásicas bibasales. Focos parcheados en vidrio esmerilado y pequeñas áreas de relleno alveolar de predominio peribroncovascular en el pulmón derecho. No se identifica derrame pleural. Grandes vasos mediastínicos de trayecto y calibre normales. Cavidades cardíacas de tamaño normal. No se observa derrame pericárdico. No se observan linfonodos mediastínicos ni hiliares aumentados de tamaño.

Impresión:
Neumotórax derecho. Opacidades en vidrio esmerilado y de relleno alveolar pulmonares derechas, inespecíficas, que pudieran ser de naturaleza inflamatoria - infecciosa. Moderado enfisema de partes blandas toracoabdominal y cervical derecho.